Informe de TC de tórax

Hallazgos:
Vía aérea principal permeable. Tubo traqueal correctamente de 33 mm la carina. No identifico focos de condensación. sin imágenes de condensación ni nódulos sospechosos. Enfisema centroacinar y enfisema paraseptal leve. Leve derrame pleural bilateral, mayor a derecha. A derecha presenta algunos bordes convexos. sugerente de loculación. No identifico neumotórax. Corazón aumentado de tamaño a expensa de cavidades derechas. Posible defecto de llena en auricula derecha sugerente de trombo (imagen 177). Sin derrame pericárdico significativo. Defecto de llenado del segmento anterior del lóbulo superior derecho. Tronco arteria pulmonar de 34 mm. Resto de los grandes vasos mediastínicos de trayecto y calibre normales. Ateromatosis parcialmente calcificada en aorta. Minima cantidad de gas en vena innominada y vena yugular derecha. No se observan adenopatías mediastínicas. Esqueleto torácico sin lesiones de aspecto agresivo. Edema difuso de partes blandas.

Impresión:
Defecto de llenado para la rama segmentaria anterior del lóbulo superior derecho, sugerente de tromboembolismo pulmonar. Dilatación de cavidades cardíacas derechas y moderado aumento del diámetro de la arteria pulmonar.Posible trombo intracavitario en orejuela derecha. Derrame pleural bilateral de leve cuantía, con signos de loculación a derecha. leve enfisema centroacinar y paraseptal leve. Ateromatosis parcialmente calcificada la aorta.